TOMOGRAFÍA COMPUTADA DE TÓRAX

HALLAZGOS:
Se obtuvo buena representación del tronco y las ramas de la arteria pulmonar. No se observan defectos de llenado sugerentes de trombos. Calibre del tronco de la arteria pulmonar alcanza 2,8 cm. La relación entre el diámetro del ventrículo derecho y el ventrículo izquierdo es menor a 1. No se observa derrame pericárdico ni derrame pleural. A nivel del parénquima pulmonar no observo focos de condensación. Nódulos pulmonares y pleurales derechos compatibles con implantes secundarios sin cambios significativos. Adenopatias paraaorticas, paratraqueales e hiliares bilaterales de similares caracteristicas. El calibre de las arterias bronquiales se encuentra dentro de lo normal.

IMPRESIÓN:
Examen negativo para TEP. Implantes secundarios pulmonaresy pleurales, sin variaciones significativas.